Descripción de hallazgos: Árbol traqueo bronquial principal permeable. Pulmones hipoinsuflados. No se observan imágenes de condensación ni nódulos sospechosos. Opacidades y por ventilatorias posteriores bilaterales. Superficies pleurales y pericardio sin alteraciones. Grandes vasos mediastínicos de calibre y trayecto normales, permeables. Ateromatosis cálcica aórtica y de vasos supra aórticos. Corazón de tamaño normal. Calificaciones coronarias. Linfonodos mediastínicos de tamaño normal. Esqueleto toráxico sin evidencia de lesiones traumáticas ni destructivas.
Impresión: Examen sin evidencias de diseminación secundaria en el tórax. Ateromatosis cálcica aorto coronaria y de vasos supra aórticos.